HALLAZGOS:
Árbol traqueo-bronquial principal permeable. Enfermedad pulmonar difusa fibrosante caracterizada por opacidades reticulares subpleurales de predominio basal mayores a izquierda, asociadas a bronquiolectasias por tracción. Zonas focales de pequeños quistes pulmonares periféricos en LSI y ambas bases. Focos de relleno alveolar periféricos en el lóbulo inferior izquierdo. Algunas áreas de vidrio esmerilado en el segmento posterior del lóbulo superior derecho. No se observa nódulos sospechosos. Leve derrame pleural izquierdo. Corazón de tamaño aumentado. Grandes vasos mediastínicos de trayecto y calibre normales. Ateromatosis calcificada aortica y de vasos supraaórticos. Adenopatías mediastínicas paratraqueales superiores e inferiores a derecha, subcarinales y del hilio izquierdo de hasta de 15 mm. Esqueleto torácico sin lesiones destructivas evidentes. Espondilosis dorsal. Calcificación en las partes blandas de la región mamaria izquierda. Masa sólida hepática derecha hipovascular de 64 mm. Quistes renales bilaterales de aspecto simple, mayor exofítico a izquierda de 22 mm.

IMPRESIÓN DIAGNÓSTICA:
Enfermedad pulmonar difusa fibrosante, que puede corresponder a UIP. Focos de relleno alveolar en el lóbulo inferior izquierdo, posiblemente de origen inflamatorio - infeccioso. Leve derrame pleural izquierdo. Adenopatías mediastínicas. Ateromatosis aórtica. Masa hepática derecha de aspecto neoplásico.